Informe de TC de tórax
Hallazgos: Traquea y bronquios permeables, de calibre normal. No se observan focos de condensación ni nódulos mayores de 3 mm. Finas opacidades lineales residuales en el lóbulo superior derecho. Superficies pleurales normales, sin derrame. Aorta torácica y arteria pulmonar de calibre conservado. Corazón de tamaño normal. No se observan adenopatías hiliares o mediastínicas. Fractura de la octava, novena y décima costilla derecha, la primera con signo de consolidación. En la novena se observan puentes óseos periféricos y la décima costilla no evidencia consolidación radiológica.
Impresión: Fracturas costales derechas.